TC de tórax
Hallazgos: Vía aérea principal permeable. Tubo traqueal a 46 mm de la carina. Neumotórax laminar bilateral, en contexto postquirúrgico. No se observa focos de condensación. Bandas atelectásicas bibasales, mayores a izquierda. Derrame pleural laminar bilateral. Grandes vasos mediastínicos permeables. Corazón de tamaño normal. Hipertrofia ventricular izquierda. Prótesis valvular aórtica y de aorta ascendente. Moderada cantidad líquido pericárdico, con densidad espontánea de alrededor de 39 UH, con escasas burbujas de gas, el bolsillo de mayor tamaño posterolateral izquierdo mide 20 mm. No se delimita colecciones mediastínicas pero se observa aumento de densidad y leve cantidad de líquido en el mediastino anterior, también en el contexto postquirúrgico. Disminución de calibre de la vena innominada en su tercio medio, en relación a los cambios quirúrgicos mediastínicos antes descritos. Linfonodos mediastínicos paratraqueales superiores e inferiores derechos aumentados de tamaño hasta 10 mm. Catéter yugular derecho con extremo distal en vena cava superior. Sonda enteral avanzada a estómago. Drenajes subxifoideos pleurales bilaterales en cisuras mayores y en el mediastino anterior. Electrodos epicárdicos. Secuelas de fracturas costales. Alambres de esternotomía bien alineados, sin evidencia de osteólisis o dehiscencia esternal. Mínimo enfisema partes blandas cervical inferior. Contenido hiperdenso en el lumen vesicular. Cálculo renal izquierdo coraliforme y atrofia renal izquierda.
Impresión diagnóstica: Moderada cantidad de líquido pericárdico, con contenido hemático, pudiera estar en contexto postquirúrgico. Neumotórax y derrame pleural laminar bilateral, en este mismo contexto. Disminución de calibre de la vena innominada. Adenopatías mediastínicas derechas.